Informe de TC de tórax
Descripción de hallazgos: Árbol traqueo-bronquial principal permeable. Arquitectura pulmonar conservada. No se observa imágenes de condensación. Los nódulos descritos previamente en el LID (Im 107) y LII (Im 95) no presentan cambios. Otras dos opacidades nodulares izquierdas tampoco han variado. No han aparecido otros nódulos. Superficies pleurales y pericardio sin alteraciones. Corazón de tamaño normal. Pericardio sin alteraciones. Grandes vasos mediastínicos de calibre conservado, permeables. El tronco de la arteria pulmonar mide 22 mm. No se identifica linfonodos mediastínicos aumentados de tamaño. No se visualizan lesiones óseas destructivas. Reservorio de QT en región pectoral derecha, con extremo distal del catéter ubicado en tronco venoso braquiocefálico derecho.
Impresión: Nódulos pulmonares estables.